TOMOGRAFÍA COMPUTADA DE TÓRAX

DESCRIPCIÓN DE HALLAZGOS:
Árbol tráqueo-bronquial principal permeable. El nódulo de 6 mm del segmento apicoposterior del LSI y el nódulo de 4 mm del segmento superior del lóbulo inferior izquierdo no presentan cambios de tamaño (ambos habían aumentado de tamaño en relación a controles previos). Los restantes nódulos y opacidades focales irregulares no han experimentado cambios. No se observa derrame pleural. No se observa linfonodos mediastínicos aumentados de tamaño. Corazón de tamaño normal. Grandes vasos mediastínicos de calibre normal. Placas de ateroma parietales aórticas, algunas calcificadas. Arteria subclavia derecha aberrante. Quiste renal izquierdo con contenido denso, sin cambios.

IMPRESIÓN:
Nodulos pulmonares estables en tamaño (incluidos los dos que habían experimentado crecimiento en ultimo control).